Tomografía computada de tórax

Descripción de hallazgos:
No se observan defectos de llene en el árbol arterial pulmonar compatibles con trombos. Tronco de la arteria pulmonar de 29 mm de diámetro. Cámaras cardiacas de tamaño conservado, con relación VD/VI < 1. Grandes vasos mediastínicos sin alteraciones. No se observan linfonodos mediastínicos aumentados de tamaño. Superficies pleurales y pericardio sin alteraciones. Árbol traqueo-bronquial principal permeable. Nódulo de 4 mm en es segmento apical del LSD, nódulo de 2 mm en el segmento apico-posterior del LSI, Cambios degenerativos del esqueleto dorso - lumbar. Pulmones adecuadamente insuflados, bandas atelectásicas subsegmentarias basales derechas. Aorta abdominal y arterias iliacas comunes, iliacas internas e iliacas externas permeables y de calibre conservado. Presentan multiples placas de ateroma blandas y calcificadas, ninguna de las cuales genera estenosis mayor a 30%. Imágenes sugerentes de ulcera penetrante a nivel de la aorta aobdominal a nivel de la salida de la arteria mesentérica inferior y previo a la bifurcación en arterias iliacas. Tronco celiaco y arteria mesentérica superior permeables, sin áreas de estenosis. Arteria mesentérica inferior permeable. Arterias renal derecha permeables, de calibre conservado, sin áreas de estenosis. Placa de ateroma calcificada a nivel del origen de la arteria renal izquierda que produce una estenosis de aproximadamente el 70% a este nivel . No se observan formaciones aneurismáticas. Eje porto-espleno-mesentérico y venas hepáticas permeables. Vena cava inferior y venas iliacas comunes, iliacas internas e iliacas externas permeables, de calibre y trayecto normales. Hígado de forma, tamaño y densidad normales, sin lesiones focales. Vía biliar de calibre normal. Vesícula biliar distendida, con edema de su pared, presenta una imagen de 7 mm, redondeada, con densidad calcica. Páncreas, bazo, riñones y glándulas suprarrenales de forma y tamaño normales. Tres imágenes compatibles con bazos accesorios de hasta 6 mm No se observa nefrolitiasis ni hidronefrosis. Vejiga distendida, de pared fina, con contenido homogéneo. Próstata de tamaño normal. Estómago no distendido, de pared no evaluable. Intestino delgado y colon de disposición y calibre normales. No se observa líquido libre peritoneal ni linfonodos retroperitoneales mayores a 10 mm.

Impresión:
Colelitiasis asociado a edema de las paredes de la vesicula biliar, correlacionar con ultrasonido. Imágenes compatibles con ulceras penetrantes aorticas a nivel de aorta abdominal. Estenosis a nivel del ostium de la arteria renal izquierda. Ateromatosis aortoilíaca según lo descrito. Pequeños nodulos pulmonares de naturaleza indeterminada.